Tomografía computada de tórax

Hallazgos:
Vía aérea principal permeable. No se observa focos de condensación. Patrón intersticial pulmonar bilateral caracterizado por retículo intralobulillar de distribución periférica, asociado a bronquiolectasias por tracción y leve vidrio esmerilado, con gradiente craneocaudal. No se observa panalización ni nódulos pulmonares sospechosos. No se identifica derrame pleural. Grandes vasos del mediastino permeables y de calibre conservado. Calcificaciones parietales aórticas y en troncos supraaórticos. Corazón de tamaño normal. No se observa derrame pericárdico. Calcificaciones en arterias coronarias. Linfonodos mediastínicos paratraqueales inferiores bilaterales, subaórticos e hiliares bilaterales aumentados de tamaño hasta 16 mm. Esqueleto torácico sin lesiones infiltrativas. Acuñamiento del cuerpo vertebral L1. Pequeña hernia hiatal por deslizamiento. Dilatación de la vía biliar extrahepática hasta 12 mm en el colédoco.

Impresión:
Enfermedad pulmonar difusa con fibrosis, con patrón de posible UIP. Adenopatías mediastínicas e hiliares bilaterales, inespecíficas. Ateromatosis aortocoronaria.